Informe de TC de tórax

Descripción de hallazgos:
Examen técnicamente adecuado, con buena opacificación de la arteria pulmonar y sus ramas. Defectos de llene hipodensos y centrales con dilatación de ramas de la arteria pulmonar para en lóbulo superior derecho y para el segmento basal posterior del lóbulo inferior derecho, esta última de menor magnitud en comparación con el estudio previo. No se identifican otros defectos de llene del árbol arterial pulmonar. Tronco la arteria pulmonar mide 27 mm. Crecimiento de la aurícula izquierda, con relación VD/VI < 1. Grandes vasos mediastínicos de calibre y trayecto normales. No se observan linfonodos mediastínicos aumentado de tamaño. Superficies pleurales y pericardio sin alteraciones. Árbol traqueo-bronquial principal permeable. No se identifica imágenes de condensación. Bandas atelectásicas subsegmentarias en ambos lóbulos inferiores. Varios nódulos pulmonares periféricos en los lóbulos superiores, sin variaciones significativas en comparación con el estudio previo. No se observan nódulos de carácter sospechosos. Esqueleto torácico sin lesiones traumáticas ni infiltrativas evidentes. Glándula tiroides aumentada de tamaño a expensas de un nódulo hipodenso en el lóbulo derecho, sin cambios.

Impresión:
Tromboembolismo pulmonar derecho, sin signos de sobrecarga ventricular derecha. Dilatación de aurícula izquierda. Nódulo tiroideo derecho. Pequeños nódulos pulmonares bilaterales de naturaleza indeterminada, sin cambios.